Hallazgos:
Árbol tráqueo-bronquial principal permeable. Grandes vasos mediastínicos de trayecto y calibre normal. Tronco pulmonar mide 29 mm. Nódulo de 3 y 4 mm en el segmento basal lateral del lobulo inferior izquierdo. No se observa derrame pleural. No se observa linfonodos mediastínicos aumentados de tamaño. Corazón de tamaño normal.

Impresión:
Pequeños nodulos pulmonares de naturaleza indeterminada.